TC de tórax
Hallazgos: Se obtiene adecuada opacificación del tronco de la arteria pulmonar, sus ramas principales, lobares, segmentarias y subsegmentarias, sin imágenes de trombos. El tronco de la arteria pulmonar mide 25 mm de diámetro. Aorta torácica y troncos supraaórticos de calibre normal y permeable. La aorta ascendente mide 33 mm y la descendente 24 mm. Corazón de tamaño normal, sin derrame pericárdico. Árbol traqueo bronquial principal permeable. Glándula tiroides de tamaño normal con nódulo hipodenso de 14 mm en el lóbulo tiroideo izquierdo. No observo linfonodos mediastínicos mayores de 10 mm. Leve derrame pleural bilateral con atelectasia parcial en el aspecto posterior de ambos lóbulos inferiores. No se observa imágenes de condensación ni masas.
Impresión: Examen negativo para TEP. Leve derrame pleural con atelectasia bibasal.